Informe de TC de tórax
Descripción de hallazgos: Árbol tráqueo-bronquial principal permeable. Grandes vasos mediastínicos de trayecto y calibre normal. Arteria pulmonar 22 mm, aorta ascendente 32 mm y descendente 22 mm Pulmones bien insuflados, sin imágenes de condensación Nódulo de 3 mm en el lóbulo superior derecho. Nódulo de 2 mm en el lóbulo superior izquierdo. Pequeños nodulos adosados a la superficie pleural a izquierda, compatibles con linfonodos intrapulmonares. No se observa derrame pleural. No se observa linfonodos mediastínicos aumentados de tamaño. Corazón de tamaño normal. Cambios degenerativos vertebrales.
Impresión: Pequeños nódulos pulmonares de aspecto indeterminado.